TC DE TÓRAX

HALLAZGOS:
Artefacto de movimiento. Adecuado contraste de arteria pulmonar y ramas principales. No se observa defectos de llene sugerente de trombos. El tronco de la arteria pulmonar mide aproximadamente 28 mm. Corazón globalmente aumentado de tamaño, con crecimiento de ambas aurículas. Extensas calcificaciones en arterias coronarias. Moderado derrame pericárdico. Aorta torácica permeable y de calibre normal, con placas de ateroma calcificadas parietales y en troncos supraaórticos. Leve dilatación de las arterias bronquiales en la región paratraqueal inferior izquierda. Linfonodos mediastínicos de tamaño normal. Traquea y bronquios principales permeables. No se observan imágenes de condensación. Algunos nódulos pulmonares bilaterales menores de 4 mm. Gran hernia hiatal por deslizamiento que contiene el fondo y el cuerpo gástrico, que comprime y desplaza las estructuras adyacentes con disminución de calibre de los bronquios para los segmentos basales del lóbulo inferior izquierdo, los que se encuentran permeables. Existe menor densidad vascular en dicho lóbulo. No se observa derrame pleural ni neumotórax. Nódulo hipodenso tiroideo izquierdo de 8 mm.

IMPRESIÓN:
Examen sin evidencias de tromboembolismo pulmonar. Cardiomegalia. Moderado derrame pericárdico. Ateromatosis cálcica aórtica, de troncos supraaórticos y de arterias coronarias. Gran hernia hiatal por deslizamiento según lo descrito. Pequeños nódulos pulmonares bilaterales de naturaleza indeterminada. Nódulo tiroideo izquierdo.